Informe de TC de tórax
Hallazgos: Cánula traqueal bien posicionada. Árbol traqueo-bronquial principal permeable. Tapones mucosos en la vía aérea distal de los lóbulos inferiores. Múltiples nódulos centrolobulillares mal definidos, con algunas imágenes de “árbol en brote”, algunos confluentes formando áreas de condensación periféricas, en lóbulos inferiores y segmento posterior del lóbulo superior derecho, de significativa mayor cuantía y extensión que en estudio previo. Leve enfisema paraseptal en ápices pulmonares. Superficies pleurales y pericardio sin alteraciones. Corazón de tamaño normal. Grandes vasos mediastínicos de calibre y trayecto conservado. Linfonodo hiliar derecho de 14 mm. Sonda en el esófago torácico con extremo distal en abdomen. Esqueleto torácico sin lesiones infiltrativas ni traumáticas evidentes. Catéter yugular derecha con extremo en la unión cavo atrial.
Impresión diagnóstica: Nódulos centrolobulillares bilaterales y áreas de condensación en lóbulos inferiores, de mayor cuantía que en estudio previo, lo que sugiere origen inflamatorio/infeccioso. En el diagnóstico diferencial considerar aspiración. Leve enfisema pulmonar.